Hallazgos:
Árbol traqueo-bronquial principal permeable. Múltiples opacidades en vidrio esmerilado pulmonares bilaterales, parcheadas, de predominio peribroncovascular, mayor en el lóbulos superior izquierdo y medio, parcialmente confluentes, con relativo respeto de las bases pulmonares, algunas de morfología nodular y con brocograma aéreo en su interior. Se asocian a leve engrosamiento septal e imágenes quísticas de pared gruesa de hasta 6 mm. No se observa derrame pleural ni focos de condensación delimitados. Bandas atelectásicas bibasales. Corazón de tamaño normal. No se observa derrame pericárdico. Grandes vasos mediastínicos de trayecto y calibre normales. No se observan linfonodos mediastínicos aumentados de tamaño. Esqueleto torácico sin evidencias de lesión ósea destructiva. Calcificación de 2.5 mm en el seno renal derecho.

Impresión:
Opacidades pulmonares bilaterales en vidrio esmerilado según lo descrito, que impresiona de naturaleza inflamatoria - infecciosa. Considerar agente infeccioso oportunista. Nefrolitiasis derecha no obstructiva.